Tomografía computada de tórax

Hallazgos:
Árbol traqueo-bronquial principal permeable. Parénquima pulmonar sin imágenes de condensación ni nódulos. No se observan linfonodos mediastínicos aumentados de tamaño. Corazón de tamaño normal. Grandes vasos mediastínicos de trayecto y calibre normal, permeables. Superficies pleurales y pericárdica sin alteraciones. Tiroides levemente aumentada de tamaño. Esqueleto torácico sin alteraciones

Impresión diagnóstica:
Examen sin evidencias de diseminación torácica de primario conocido.